Informe de TC de tórax
Antecedentes: Control de nódulos pulmonares. TBC. Se compara con estudio de enero 2020.
Hallazgos: Árbol traqueo bronquial principal permeable. Sin imágenes de condensación. El nódulo pulmonar del lóbulo medio no presenta cambios significativos al comparar con estudio anterior. Medía 13 x 10 mm y actualmente 14 x 10 mm. (Imagen 207). Los nódulos con atenuación en vidrio esmerilado tampoco presentan variaciones. Cicatriz en banda con calcificaciones en el lóbulo superior derecho de aspecto secuelar. Trazas de enfisema centrolobulillar. Superficies pleurales y pericardio sin alteraciones Corazón de tamaño normal. Grandes vasos mediastínicos de trayectos y calibres normales Ateromatosis aorta ascendente, cayado, descendente y porciones visibles de troncos supra aórticos y aorta abdominal. Linfonodos para aórticos e hiliares calcificados. No se observan linfonodos hiliares ni mediastínicos aumentados de tamaño. Espondilosis dorsal, no se observan lesiones óseas destructivas. Quiste tiroideo izquierdo de 7 mm.
Impresión: Cicatriz parenquimatosa en el LSD. Nódulo de aspecto sospechoso en el lóbulo medio (imágenes 207) sin cambios significativos. Nódulos en vidrio esmerilado bilaterales, estables.